Tomografía computada de tórax
Hallazgos: Tráquea y bronquios permeables. Leve derrame pleural bilateral. Condensación en ambos lóbulos inferiores, mayor a izquierda, asociado al derrame pleural. Grandes vasos de configuración y calibre normal. Lipomatosis mediastínica. Corazón de tamaño conservado. No se observa linfonodos hiliares o mediastínicos aumentados de tamaño.
Impresión: Condensación en ambos lóbulos inferiores asociado a derrame pleural. Lipomatosis mediastínica.